Informe de TC de tórax

ANTECEDENTES CLINICOS: Etapificación.Ca de colon sigmoides. HALLAZOGOS: Árbol tráqueo bronquial principal permeable. Grandes vasos mediastínicos de calibre y trayecto normal. No se identifican imágenes sugerentes de condensación ni nódulos pulmonares. Superficie pleural y pericardio sin alteraciones. Corazón de tamaño normal. No se observan adenopatías mediastínicas. Esqueleto torácico sin lesiones traumáticas ni destructivas evidentes en este examen.

Impresión:
Examen negativo para diseminación tumoral.